TC de tórax
Antecedentes clínicos de Ca de mama en etapificación. Tratamiento con radioterapia y quimioterapia. Se dispone de tomografía computada de marzo del 2018 para comparar. Hallazgos. Tráquea y bronquios de calibre normal, permeables. Han aparecido focos de condensación nodulares subpleurales en segmentos apical y anterior del lóbulo superior derecho y un área de vidrio esmerilado en el segmento lateral del lóbulo medio. Rebordes pleurales lisos. Corazón de tamaño y configuración normales. Arteria pulmonar de calibre normal. Aorta de calibre y trayecto normales. Catéter de reservorio quimioterapia con extremo distal en vena cava superior. No se han agregado adenopatías en mediastino ni axilares. Cambios postratamiento mamarios y axilares derechos. No se observa lesiones óseas destructivas.
Impresión: Focos de condensación nodulares en lóbulo superior derecho y vidrio esmerilado del lóbulo medio que pueden ser de origen inflamatorio - infeccioso o actínico. Se sugiere controlar.